Tomografía computada de tórax

Hallazgos:
Tráquea y bronquiofuentes permeables. Grandes vasos mediastínicos de calibre y trayecto conservado. Se observan densidades centrolobulillares con configuración en árbol en brote y de predominio en ambos lóbulos superiores. Zonas de hipertransparencia en ambos pulmones, con vasos de menor calibre. Nódulos pulmonares sólidos de 5 y 6 mm en segmento posterior del lóbulo superior derecho y segmento lingular superior del lóbulo superior izquierdo. Fenómenos atelectásicos basales en lóbulo inferior derecho. Corazón de tamaño conservado. Pericardio sin alteraciones. No se observan linfonodos mediastínicos mayores de 10 mm. Fracturas costales bilaterales, algunas con callo óseo en formación. En cortes abdominales altos destaca líquido perihepático y periesplénico. No se observa derrame pleural ni neumotórax.

Impresión diagnóstica:
Los hallazgos a nivel del parénquima pulmonar son concordantes con bronquiolitis infecciosa. Las zonas hipertransparentes con vasos de menor calibre posiblemente correponder a manifestación de bronquiolitis constrictiva. Nódulos pulmonares de aspecto indeterminado. Fracturas a nivel del arco posterior costales derechas.